Informe de TC de tórax
Descripción de hallazgos: Tráquea y bronquios principales permeables. No observo masas ni nódulos pulmonares sospechosos. No hay signos de derrame pleural ni de neumotórax. La aorta y la arteria pulmonar son de calibre normal y permeables. Ganglios paratraqueales inferiores derechos (2) que miden hasta 8 mm, presentes en el estudio previo. No se observan adenopatías axilares, ni supraclaviculares. Incremento difuso de la densidad del esqueleto visible, ya descrito y sin cambios con respecto al examen previo.
Impresión: Neoplasia de próstata, con extensa diseminación ósea. No hay variación significativa respecto a control previo. INFORME PACIENTE PROTOCOLO SEGÚN RECIST LESIONES TARGET : no hay LESIONES NO TARGET Nº Órgano Subsitio 1 lesiones oseas escleroticas esqueleto axial Presente X LESIONES NUEVAS: No hay